Informe de TC de tórax
Descripción de hallazgos: Examen técnicamente limitado por artefacto de movimiento respiratorio. Vía aérea principal permeable. Opacidades focales en vidrio esmerilado bilaterales en ambos lóbulos superioes e inferiores, de predominio en el lóbulo inferior derecho. Engrosamiento septal liso bibasal y bi apical, inespecífico. No se observa derrame pleural. Corazón aumentado de tamaño. Calcificación de vasos coronarios. No se observa derrame pericárdico Grandes vasos mediastínicos de calibre normal, con ateromatosis aórtica y de vasos supraaórticos. Múltiples adenopatías cervicales inferiores, supraclaviculares, axilares, mediastínicas, paracardíacas, en la pared torácica anterior y lateral (incluidas ambas cadenas mamarias internas) homogéneas, con densidad de partes blandas, de bordes bien definidos, de hasta 25 mm en su eje menor. Fracturas antiguas bilaterales en el aspecto anterior de arcos costales anteriores medios. Cambios degenerativos de columna dorsal.
Impresión diagnóstica: Adenopatías cervicales inferiores, supraclaviculares, axilares, mediastínicas, paracardíacas, en la pared torácica anterior y lateral, compatibles con trastorno linfoproliferativo. Opacidades focales en vidrio esmerilado bilaterales, de naturaleza indeterminada. Cardiomegalia leve. Ateromatosis aortocoronaria y de vasos supraaórticos. Examen técnicamente limitado.